TC de tórax

Hallazgos:
Lobectomía inferior derecha. No se observa alteración a nivel del muñon bronquial. Derrame pleural encapsulado en la base del hemitorax derecho, con burbujas de gas en su espesor. Las hojas pleurales se observan engrosadas. Este derrame se continua con una colección aérea compleja en el seno costofrenico lateral, a su vez comunicada a la cavidad abdomina por un fino trayecto fistuloso que se dirige hacia el angulo hepatico del colon, sin lograr demostrarse una clara comunicación con éste. En la base del hemitorax derecho Pulmon izquierdo sin alteraciones. Camaras cardiacas de tamaño normal.